Informe de TC de tórax

Hallazgos:
Árbol traqueo-bronquial principal permeable, con leve engrosamiento parietal bronquial difuso. Pulmones adecuadamente insuflados, sin imágenes de condensación ni nódulos sospechosos. Bandas atelectásicas subsegmentarias bibasales. No se identifica derrame pleural ni neumotórax. Aumento del tamaño cardíaco global, sin derrame pericárdico. Calcificaciones parietales coronarias y del plano valvular aórtico. Ateromatosis mixta aórtica y de vasos supraaórticos. Dilatación aneurismática de la aorta torácica. La aorta ascendente mide 53 mm de diámetro y la aorta descendente mide 30 mm de diámetro. Origen común del tronco braquiocefálico derecho arteria carotídea izquierda. Dilatación del tronco de la arteria pulmonar, mide 35 mm de diámetro. No se observan linfonodos mediastínicos ni axilares aumentados de tamaño. Esqueleto torácico sin lesiones infiltrativas ni traumáticas.

Impresión:
Dilatación aneurismática de la aorta torácica Dilatación del tronco de la arteria pulmonar. Ateromatosis aórtica, supraaórtica y coronaria. Degeneración cálcica de la válvula aórtica.